Tomografía computada de tórax

Hallazgos:
Examen técnicamente adecuado, con buena opacificación de la arteria pulmonar y sus ramas. No se observan defectos de llene en el árbol arterial pulmonar compatibles con trombos. Tronco de la arteria pulmonar de 26 mm de diámetro. Cámaras cardiacas de tamaño conservado, con relación VD/VI < 1. Grandes vasos mediastínicos sin alteraciones. Superficies pleurales y pericardio sin alteraciones. Vía aérea central permeable. Focos de condensación - atelectasia en zonas de declive en forma bilateral. Esqueleto torácico sin lesiones. Sonda enteral cursando por el esófago hacia el abdomen. Leve neumoperitoneo.

Impresión:
Examen sin evidencias de tromboembolismo pulmonar. Focos de condensación - atelectasia en zonas de declive en forma bilateral. Leve neumoperitoneo.